Tomografía computada de tórax

Descripción de hallazgos:
Árbol traqueo-bronquial principal permeable. Leve engrosamiento bronquial. No han agregado imágenes de condensación ni nódulos pulmonares sospechosos. Nódulos de 4 mm en la cisura mayor derecha y subpleural en segmento superior el LID, y otro de 7 mm en la cisura mayor izquierda, con las características de linfonodos. Fina banda atelectásica en la língula no visualizada en previo y otras bibasales que persisten sin cambios. Superficies pleurales y pericardio sin alteraciones. Corazón de tamaño normal. Grandes vasos mediastínicos de trayecto y calibre normales. No se observan linfonodos mediastínicos aumentados de tamaño. Fractura del aspecto lateral del noveno arco anterior derecho, con signos de consolidación en evolución y leve reacción perióstica, sin cambios significativos. Cambios degenerativos en columna dorsal. No se observan lesiones infiltrativas evidentes en esqueleto torácico. Incidentalmente se observan lesiones focales hepáticas de aspecto quístico de hasta 8 mm, sin cambios respecto a estudios previos.

Impresión diagnóstica:
Fractura del noveno arco costal anterior derecho, con signos de consolidación en evolución, sin cambios significativos. Resto sin cambios.